TC de tórax

Hallazgos:
Árbol traqueo-bronquial principal permeable. Impactaciones mucosas en el segmento lateral del lóbulo medio. Pulmones sin imágenes de condensación ni nódulos sospechosos. No se observa signos de enfermedad pulmonar intersticial. Superficies pleurales y pericardio sin alteraciones. Corazón de tamaño normal. Grandes vasos mediastínicos de calibre y trayecto normales. El tronco arterial pulmonar es de calibre normal, mide 20 mm. No se observa linfonodos mediastínicos aumentados de tamaño. Esqueleto torácico sin lesiones traumáticas ni infiltrativas evidentes.

Impresión:
Examen sin hallazgos patológicos.